DESCRIPCIÓN DE HALLAZGOS: Arbol tráqueo bronquial principal de calibre conservado y permeable. En comparación con el estudio anterior existe un discreto aumento de las imágenes en vidrio esmerilado del lóbulo medio e inferior izquierdo. Además a nivel del lóbulo medio y en ambas bases han aparecido pequeños nódulos centro-lobulillares con un halo de vidrio esmerilado. Banda atelectásica basal izquierda. No se observa derrame pleural ni neumotórax. Aorta torácica, tronco de arteria pulmonar y troncos arteriales supraaórticos de calibres conservados. Corazón de tamaño normal sin derrame pericárdico. No se identifican adenopatías mediastínicas. Las adenopatías paraaórticas descritas previamente permanecen sin cambios.
IMPRESIÓN: Los hallazgos descritos a nivel pulmonar son compatibles con neumonia aspirativa o bronquiolitis infecciosa.